Tomografía computada de tórax

Descripción de hallazgos:
Tubo de traqueostomía, bien posicionado. Persiste defecto lineal no oclusivo en rama subsegmentaria basal posterior derecha, compatible con tromboembolismo conocido. Se ha retirado un tubo de pleurostomia derecho, persisitiendo el de ubicación en tercio medio, sin cambios de posición ni colecciones en su trayecto. Neumotórax derecho de leve menor magnitud. Engrosamiento difuso de la pleura visceral derecha, sin cambios. Derrame pleural izquierdo con componente hemático, loculado , de menor cuantía. Ha desaparecido el neumotórax izquierdo. Han disminuido cambios inflamatorios del tejido adiposo en el mediastino, diminuta burbuja de gas en mediastino anterior. No se demostró colecciones. Tras la administración de contraste oral, no se observa paso del medio de éste hacia cavidades pleurales ni mediastino. Corazón de tamaño normal. Derrame pericárdico leve, sin cambios. Reexpansión parcial del LID, con aparición de imágenes de relleno alveolar y bronquiectasias en segmentos basal posterior y lateral. Dos sondas enterales, una en esófago distal y otra en cavidad gástrica. Leve enfisema de partes blandas de pared costal posterolateral derecha, en relación al trayecto del tubo pleural retirado. Se ha retirado catéter venoso subclavio derecho. Resto del examen sin variaciones significativas.

Impresión:
Reexpansión parcial del LID, con focos de relleno alveolar y bronquiectasias. Derrame pleural izquierdo loculado, de menor magnitud. Resolución de neumotórax izquierdo. Neumotórax derecho asociado a engrosamiento de la pleura visceral derecha, de leve menor cuantía. Disminución de los cambios inflamatorios del mediastino, sin evidenciarse colecciones. Derrame pericárdico leve, sin cambios. Resto sin cambios.